Informe de TC de tórax
Descripción de hallazgos: Vía aérea principal permeable. Persisten sin cambios significativos las atelectasias segmentarias bibasales, mayores a izquierda. No se observa focos de condensación ni nódulos sospechosos. Derrame pleural bilateral leve, mayor que en examen previo. Grandes vasos mediastínicos de calibre normal. Calcificaciones parietales en la raíz aórtica y en arterias coronarias. Corazón de tamaño normal, no se observa derrame pericárdico, tampoco adenopatías. Sin lesiones óseas de carácter agresivo.